TC DE TÓRAX

DESCRIPCIÓN DE HALLAZGOS:
Examen técnicamente adecuado, con buena opacificación de la arteria pulmonar y sus ramas. Ya no se observan los defectos de llene sugerente de trombo presentes en estudio previo. Tronco de la arteria pulmonar de 27 mm de diámetro. Cámaras cardiacas de tamaño conservado, con relación VD/VI < 1. Resto de grandes vasos mediastínicos sin alteraciones. No se observan linfonodos mediastínicos aumentados de tamaño. No se observa derrame pleural. Derrame pericardico laminar, sin cambios. Árbol traqueo-bronquial principal permeable. No se observan sin imágenes de condensación. Leve enfisema paraseptal en lobulos superiores. Esqueleto torácico sin lesiones traumáticas ni infiltrativas evidentes.

IMPRESIÓN:
Sin evidencia de tromboemboembolismo pulmonar actual. Laminar derrrame pericárdico. Enfisema pulmonar.